TC de tórax
Hallazgos: Examen técnicamente adecuado, con buena opacificación de la arteria pulmonar y sus ramas. No se observa defectos de llene en el árbol arterial pulmonar compatibles con trombos. El tronco de la arteria pulmonar mide 30 mm de diámetro. Restantes grandes vasos mediastínicos de trayecto y calibre normal. Leve ateromatosis mixta aórtica y de vasos supraaórticos. Cámaras cardiacas de tamaño conservado, con relación VD/VI < 1. Leve ateromatosis en arterias coronarias. Adenopatía paratrraqueal inferior derecha e hiliares bilaterales de hasta 10 mm. Superficies pleurales sin alteraciones. Leve derrame pericárdico, de similar cuantía. Árbol traqueo-bronquial principal permeable. Leve menor extensión y significativa menor densidad del compromiso parenquimatoso bilateral, que actualmente corresponde en mayor medida a vidrio esmerilado con engrosamiento septal interlobulillar, persistiendo focos de condensación predominantemente en segmentos posteriores de ambos lóbulos inferiores y en el segmento anterior del lóbulo superior derecho. Esqueleto torácico sin lesiones de aspecto agresivo.
Impresión: Examen sin evidencia de tromboembolismo pulmonar. Moderada regresión del compromiso parenquimatoso global, con persistencia de focos de condensación con signos de organización. El resto del estudio sin cambios significativos.